TOMOGRAFÍA COMPUTADA DE TÓRAX

HALLAZGOS:
Árbol traqueo-bronquial principal permeable. Pulmones sin imágenes de condensación. No se observa nódulos pulmonares mayores de 5 mm. Superficies pleurales y pericardio sin alteraciones. Corazón de tamaño normal. Calcificaciones coronarias. Grandes vasos mediastínicos de trayecto y calibre normales. El tronco de la arteria pulmonar mide 29 mm. Ateromatosis del arco aórtico. Troncos supraaórticos elongados. No se observa linfonodos mediastínicos aumentados de tamaño. Linfonodos calcificados subcarinales e hiliares derechos. Nódulo hipodenso tiroideo izquierdo de 7 mm. Espondilosis dorsal. Fractura antigua del arco posterior de la séptima costilla. No se observa lesiones óseas infiltrativas.

IMPRESIÓN:
Examen sin evidencias de diseminación del primario conocido. Ateromatosis aortocoronaria. Pequeño nódulo tiroideo izquierdo.